TC de tórax
Hallazgos: Se instalado prótesis traqueal bifurcada, con extremo proximal a nivel de la tráquea torácica superior en contacto con tubo de traqueostomía y extremos distales en bronquios principales, la cual se encuentra permeable. Persiste engrosamiento difuso de la pared de la tráquea y bronquios principales. Distal a la prótesis traqueal persiste también marcado engrosamiento y estenosis del segmento distal de los bronquios principales, de los bronquios lobares y segmentarios, similar a estudio previo, con excepción del bronquio lobar inferior izquierdo, que ha disminuido de calibre hasta 2 mm. El diámetro del bronquio para la língula es filiforme. Secreciones suboclusivas en el lumen distal de la prótesis bronquial y en bronquios segmentarios basales. Bronquiectasia aislada en segmento basal lateral del lóbulo inferior derecho. Cánula de traqueostomía bien posicionada. Atelectasia completa del lóbulo superior derecho y lóbulo medio. Nódulos calcificados en el LII, benignos, sin cambios. No han aparecido otros nódulos. No se identifica imágenes de condensación. Corazón de tamaño normal. Calcificaciones en arterias coronarias. Superficies pleurales y pericardio sin alteraciones. Grandes vasos mediastínicos de trayecto y calibre normales. Esqueleto torácico sin lesiones de aspecto agresivo.
Impresión diagnóstica: Control de policondritis recidivante, con prótesis traqueal bifurcada, con abundantes secreciones hacia distal y mayor estenosis del bronquio lobar inferior izquierdo. Atelectasia lobar superior derecha. Ateromatosis coronaria.